TC de tórax
Hallazgos: Árbol tráqueo-bronquial principal permeable. Grandes vasos mediastínicos de trayecto y calibre normal. Pulmones bien insuflados, sin imágenes de condensación. Pequeño nódulo pulmonar, menor de 3 mm, en el segmento superior del LID y otro paracisural en lóbulo medio, posiblemente linfonodo intrapulmonar. . No se observa derrame pleural. Linfonodo paracardiaco, de 4 mm. Linfonodos axilares aumentados en número, con tamaño y morfología conservados. Corazón de tamaño normal. Nódulo tiroideo derecho, de 8 mm. Esqueleto torácico sin alteraciones significativas.
Impresión: Pequeños nódulos pulmonares , de naturaleza indeterminada. Pequeño nódulo tiroideo derecho.